TC de tórax
Hallazgos: Examen técnicamente adecuado, con buena opacificación de la arteria pulmonar y sus ramas. No se observan defectos de llene en el árbol arterial pulmonar compatibles con trombos. Tronco de la arteria pulmonar de 32 mm de diámetro. Cámaras cardiacas de tamaño conservado, con relación VD/VI < 1. Grandes vasos mediastínicos sin alteraciones. Placas de ateroma mixta en el botón aórtico No se observan linfonodos mediastínicos aumentados de tamaño. Linfonodo hiliar derecho de 14 mm en su eje corto. Superficies pleurales y pericardio sin alteraciones. Árbol traqueo-bronquial principal permeable. Pulmones sin imágenes de condensación ni nódulos sospechosos. Ateletasias bibasales, mayor a izquierda. Esqueleto torácico sin lesiones traumáticas ni infiltrativas evidentes. Signos de daño hepático crónico. Pequeño engrosamiento focal en el fondo vesicular de 6 mm.
Impresión: Examen sin evidencias de tromboembolismo pulmonar. Dilatación del tronco pulmonar, que puede estar dado por hipertensión pulmonar. Adenopatía hiliar derecha, inespecífica. Ateromatosis aórtica. Signos de daño hepático crónico.